Tomografía computada de tórax
Hallazgos: Artefacto de movimiento respiratorio, que degrada la calidad de imagen. Árbol traqueo-bronquial principal permeable. Bronquios segmentarios subsegmentarios de paredes engrosadas asociado a tapones mucosos en la vía aérea distal, especialmente en el lóbulo inferior izquierdo. No se observa foco de condensación ni derrame pleural. Nódulo subpleural en el segmento medial del lóbulo medio de 4 mm (imagen 126). No se observa nódulos sospechosos. Tenue patrón de atenuación en mosaico pulmonar bilateral, con menor número de estructuras vasculares en las áreas de menor densidad, especialmente en los lóbulos inferiores. Corazón de tamaño normal. Grandes vasos mediastínicos de trayecto y calibre normales. Placas de ateroma calcificadas parietales aórticas. No se observan linfonodos mediastínicos aumentados de tamaño. Esqueleto torácico sin lesiones traumáticas ni infiltrativas evidentes.
Impresión: Signos de bronquiolitis constrictiva. Ateromatosis aórtica.